TOMOGRAFÍA COMPUTADA DE TÓRAX

Antecedentes clínicos de enfermedad de Sjogren. EPD? Hallazgos. Tráquea y bronquios de calibre normal, permeables. Retículo periférico subpleural que compromete de ambos lóbulos inferiores, língula y lóbulo medio con alguna bronquiectasias cilíndricas. No se observa panalización. No se identifican áreas de condensación ni lesiones nodulares pulmonares. Superficies pleurales normales. Corazón de tamaño normal. Aorta de calibre y trayecto normal. Arteria pulmonar dilatada, mide 31 mm. La relación AP/Aorta es mayor de 1. Troncos vasculares supraaórticos permeables. No se identifican adenopatías en mediastino. Esófago normal. No se identifican lesiones óseas destructivas.

IMPRESIÓN DIAGNÓSTICA:
Enfermedad pulmonar intersticial inicial con algunos elementos de fibrosis. Aumento de calibre de la arteria pulmonar sugerente de hipertensión pulmonar.